INFORME DE TC DE TÓRAX
ANTECEDENTES CLÍNICOS: Tumor maligno del testículo, seguimiento. No se cuenta con exámenes previos.
DESCRIPCIÓN DE HALLAZGOS: Artefacto por movimiento respiratorio hacia las bases, que disminuye la calidad de imagen. Vía aérea principal permeable. No se observa focos de condensación ni nódulos de carácter sospechoso. No se observa derrame pleural. Grandes vasos mediastínicos permeables y de calibre normal. Corazón de tamaño normal, no se observa derrame pericárdico. No se identifica adenopatías. Esqueleto torácico sin lesiones traumáticas o infiltrativas.
IMPRESIÓN: Sin evidencia de diseminación secundaria.